Hallazgos:
Tráquea y bronquios principales permeables y de calibre conservado. No se observan focos de condensación ni nódulos pulmonares. Grandes vasos de configuración y calibre conservado. Corazón de tamaño normal. No se observan linfonodos hiliares o mediastínicos aumentados de tamaño. Enfermedad degenerativa de columna dorsal.

Impresión diagnóstica:
Examen sin hallazgos significativos.